TC de tórax

Hallazgos:
Examen técnicamente adecuado, con buena opacificación de la arteria pulmonar y sus ramas. No se observan defectos de llene en el árbol arterial pulmonar compatibles con trombos. Tronco de la arteria pulmonar de 22 mm de diámetro. Cámaras cardiacas de tamaño conservado, con relación VD/VI < 1. Grandes vasos mediastínicos sin alteraciones. Carótida común izquierda con origen común con el tronco arterial braquiocefálico derecho. Placas parietales calcificadas en el arco aórtico y en el origen de la arteria subclavia izquierda. Masa en el segmento superior del lóbulo inferior derecho que amputa el bronquio segmentario homónimo, ya descrita en estudio previo, sin cambios. Nódulos pulmonares bilaterales, adenopatías hiliares y mediastínicas y lesiones líticas costales bilaterales, compatibles con implantes secundarios, sin cambios. Ha aparecido atelectasia basal derecha. Masas suprarrenales bilaterales. Superficies pleurales y pericardio sin alteraciones. Árbol traqueo-bronquial principal permeable. Reservorio de quimioterapia derecho con el extremo del catéter subclavio en la vena cava superior. Nódulos del tejido celular subcutáneo de la región anterior del hemitórax izquierdo de 5 y 8 mm y en la pared posterior del hemitórax derecho de 9 mm.

Impresión:
Examen sin evidencias de tromboembolismo pulmonar. Masa pulmonar en el lóbulo inferior derecho, asociada a nódulos pulmonares bilaterales, adenopatías hiliares y mediastínicas y lesiones líticas costales bilaterales, compatibles con implantes secundarios. Atelectasia basal derecha. Nódulos en el tejido celular subcutáneo de la pared anterior y posterior del tórax. Masas suprarrenales bilaterales, de aspecto secundario. Ateromatosis aortica y subclavia izquierda.